Informe de TC de tórax

Descripción de hallazgos:
Árbol traqueo-bronquial principal permeable. Bronquiectasias cilíndricas en el lóbulo medio y cilíndricas y quísticas en el lóbulo inferior derecho, estas últimas con impactación mucosa. Atelectasia del segmento basal posterior del lóbulo inferior derecho con imagen quística de aproximadamente 26 mm, de paredes finas, que es irrigada por una arteria bronquial dilatada que proviene de la aorta descendente. Nódulos en vidrio esmerilado de 9 mm en el segmento basal anterior del lóbulo inferior derecho y de 5 mm en el segmento apicoposterior de lóbulo superior izquierdo. Nódulos sólidos de 6 mm en el segmento basal anterior del lóbulo inferior derecho subpleural, de 4 mm en el segmento basal lateral del lóbulo inferior derecho y otros pequeños nódulos menores de 4 mm. Leve enfisema centrolubilillar. No se identifica derrame pleural ni neumotórax. Corazón de tamaño conservado. Grandes vasos mediastínicos de trayecto y calibre normales. Ateromatosis calcificada en el arco aórtico y aorta descendente. No se observan linfonodos mediastínicos aumentados de tamaño. Esqueleto torácico sin lesiones traumáticas ni infiltrativas evidentes. Incurvación escoliótica de columna dorsal media de convexidad izquierda. Tiroides aumentada de tamaño, con 2 nódulos tiroideos hipodensos de 14 mm a derecha y de 9 mm a izquierda, y un nódulo hiperdenso de 4 mm a derecha. Hernia hiatal por deslizamiento. Pequeños nódulos mamarios bilaterales.

Impresión:
Nódulos pulmonares sólidos y subsólidos bilaterales de naturaleza indeterminada. Bronquiectasias derechas. Atelectasia del segmento basal posterior del lóbulo inferior derecho, con lesión quística en su espesor, que puede corresponder a bronquiectasia. Leve enfisema pulmonar. Bocio multinodular. Ateromatosis aórtica. Hernia hiatal.